TC de tórax

Descripción de hallazgos:
Pulmones hipoinsuflados. Artefacto por movimiento respiratorio, mayor en las bases. Árbol traqueo-bronquial principal permeable. No se observa foco de condensación. Densidades centrolobulillares en vidrio esmerilado en el lóbulo medio. Nódulo sólido de 3 mm en el segmento medial del lóbulo medio (imagen 166), inespecífico, puede corresponder a impactación mucosa. No se observa otros nódulos. No se observa derrame pleural. Corazón de tamaño normal. Superficie pericárdica sin alteraciones. Grandes vasos mediastínicos de calibre conservados. Placas de ateroma calcificadas en el arco aórtico y aorta descendente. No se observa adenopatías mediastínicas. Imagen sacular de 22 mm de pared bien delimitada, con contenido de retención de aspecto alimentario impresiona dependiente de la pared posterolateral izquierda del esófago cervical, no se observa alteraciones del tejido adiposo circundante. En el esqueleto torácico no se observan lesiones destructivas. Pequeña calcificación mamaria derecha. Muy pequeños nódulos hipodensos tiroideos.

Impresión diagnóstica:
Nódulos centrolobulillares en el lóbulo medio, de aspecto inflamatorio. Imagen compatible con divertículo esofágico cervical. Ateromatosis aórtica.